Descripción de hallazgos: Árbol tráqueo-bronquial principal permeable. Discreto engrosamiento bronquiolar en los lóbulos superiores, con algunas impactaciones mucosas de la vía aérea distal en el lóbulo superior derecho. No se identifica imágenes de condensación ni nódulos mayores de 4 mm. Superficies pleurales y pericardio sin alteraciones. Corazón de tamaño normal. Grandes vasos mediastínicos de trayecto y calibre normal. No se observa linfonodos mediastínicos aumentados de tamaño. Pequeño linfonodos hiliares de hasta 6 mm. Esqueleto torácico óseo sin lesiones traumáticas ni infiltrativas.
Impresión: Examen sin hallazgos significativos.